INFORME DE TC DE TÓRAX
DESCRIPCIÓN DE HALLAZGOS: Tráquea y bronquios principales permeables. Pulmones expandidos con compromiso pulmonar difuso, caracterizado por opacidad reticular fina, intralobulillar, quistes pulmonares, mas abundante hacia las bases donde hay algunas pequeñas áreas en que llegan a constituir panalización, también hay opacidad en vidrio esmerilado, el compromiso se distribuye tanto en las regiones periféricas como peribroncovasculares con un ligero predominio de las bases, en forma bastante simétrica. Además hay áreas regulares de atrapamiento aéreo en ambos campos. No hay panalización como hallazgo predominante. La aorta torácica presenta calcificación acentuada, especialmente el arco, arteria pulmonar de calibre dentro de límites normales. Adenopatías mediastínicas paratraqueales, subcarinales, algunas de ellas calcificadas. No hay derrame pleural ni pericárdico.
IMPRESIÓN DIAGNÓSTICA: Enfermedad pulmonar difusa con elementos de fibrosis, el patrón tomográfico es sospechoso para neumonía intersticial por hipersensibilidad en etapa crónica. Ateromatosis aórtica.